Informe de TC de tórax
Descripción de hallazgos: Tráquea y bronquios permeables, de calibre normal. Enfermedad pulmonar intersticial fibrosa caracterizado por opacidades lineales e interfases irregulares de predominio cortical periférico asociado a extensas área de panalización y bronquiectasias por tracción, hallazgos que predominan en la región inferiores. No se observan focos de condensación, nódulos ni signos de atrapamiento aéreo. Superficies pleurales normales, sin derrame. Placas de calcio en la pared aórtica y en arterias coronarias. Corazón de tamaño normal. El tronco arterial pulmonar está aumentada levemente calibre, mide 30 mm. Linfonodos mediastínicos levemente aumentados de tamaño. No se observan lesiones óseas. Quiste renal derecho.
Impresión: Enfermedad pulmonar intersticial fibrosa con patrón de neumonía intersticial usual. Aterosclerosis aórtica y coronaria.